TC de tórax
Hallazgos: Árbol traqueo-bronquial principal permeable. Pulmones adecuadamente insuflados, sin imágenes de condensación, Nódulos sólidos de 3 y 2 mm en el segmento superior del lóbulo inferior derecho, de 2 mm en el segmento anterior de LSD; de 2mm en el segmento superior del LII, de 7 mm en el segmento ápicoposterior del LSI, Superficies pleurales y pericardio sin alteraciones. Corazón de tamaño normal. Grandes vasos mediastínicos de trayecto y calibre normales. No se observan linfonodos mediastínicos aumentados de tamaño. Esqueleto torácico sin lesiones. Bandas atelectásicas subsegmentarias bibasales.
Impresión diagnóstica: Nódulos pulmonares de naturaleza indeterminada.